TC DE TÓRAX
HALLAZGOS: Artefacto de movimiento. Vía área principal permeable. Enfisema paraseptal y centro lobulillar mayor en los lóbulos superiores. Bandas parenquimatosas densas asociadas a fenómenos de retracción del parénquima adyacente y bronquiectasias en el lóbulos superiores de aspecto cicatricial, sin cambios. En el lóbulo superior derecho se asocia a un pequeño foco de condensación periférico Pequeñas imágenes quísticas en segmentos anteriores de los lóbulos superiores y lóbulo medio, sin cambios. Nódulo en vidrio esmerilado en el segmento apical del lóbulo superior derecho de 6 mm, ya presente en estudios anteriores. Nódulos pulmonares sólidos de 4 mm en segmento anterior del lóbulo superior izquierdo y de 5 y 8 mm en los segmentos basales del lóbulo inferior izquierdo, no visibles en exámenes de 2009. No se observa derrame pleural ni neumotórax. Grandes vasos mediastínicos de trayecto conservado. El tronco de la arteria pulmonar mide aproximadamente 24 mm. Corazón de tamaño conservado. No se observa derrame pericárdico. Linfonodos mediastínicos de tamaño normal. Nódulo hipodenso tiroídeo izquierdo de 11 mm. y nódulo mamario derecho de 15 mm, sin variaciones.
IMPRESIÓN DIAGNÓSTICA: Enfisema pulmonar. Lesiones cicatriciales en lóbulos superiores; a izquierda asociado a pequeño foco de condensación periférico. Nódulos pulmonares de naturaleza indeterminada posiblemente inflamatorios.